Tomografía computada de tórax

Antecedentes:
Neoplasia gástrica operada. se dispone de estudios previos entre ellos tomografía computada del año 2017.

Descripción de hallazgos:
Vía aérea central permeable. Pulmones poco insuflados, presentando bandas de atelectasia en ambas bases. No observo nódulos pulmonares sospechosos. No observo derrame pleural ni pericárdico. Corazón aumentado de tamaño, dispositivo marcapaso con caja en pared torácica superior derecha, electrodos en la aurícula y región apical del VD. Anillo metálico valvular mitral. Válvula aórtica con moderada calcificación. No observo adenopatías mediastínicas. Reservorio subcutáneo en pared torácica superior izquierda con extremo de catéter en vena cava superior. Representación discontinua del tronco venoso braquiocefálico izquierdo , con circulación colateral, compatible con trombosis antigua no repermeabilizada.

Impresión:
Sin evidencia de diseminación torácica. Moderada esclerosis cálcica de la válvula aórtica.